Informe de TC de tórax
Descripción de hallazgos: Árbol traqueo bronquial principal permeable. La lesión del segmento apical del LSD, presenta leve mayor tamaño, actualmente mide 28 x 15 mm. No han aparecido otros nódulos sospechosos. No se observan imágenes de condensación pulmonar. El nódulo pleural derecho a nivel del quinto espacio intercostal, también es de mayor tamaño, actualmente mide 27 mm. No se observa derrame pleural. Corazón de tamaño normal. Pericardio sin alteraciones. Grandes vasos mediastínicos de calibre y trayecto normales. El tronco de la arteria pulmonar mide 26 mm. Estabilidad en tamaño de la adenopaíta hiliar derecha. No se observan otros linfonodos aumentados de tamaño. Esclerosis del arco posterior de la séptima costilla derecha, sin cambios. Resto sin cambios signiicativos.
Impresión: Leve aumento de tamaño de la lesión primaria apical derecha. Aumento significativo de tamaño del nódulo pleural derecho. Adenopatía hiliar derecha e imagen esclerótica costal estables.